Tomografía computada de tórax
Hallazgos: Árbol traqueo-bronquial principal permeable. No se observa imágenes de condensación. Nódulos de 2 mm en los segmentos apical de LSD (imagen 127), apical del lóbulo superior izquierdo (imagen 51) y en segmento lateral de LM (Imagen 222) Nódulos de 3 mm en la língula (imagen 140) y en el segmento basal lateral del lóbulo inferior izquierdo (imagen 227), sin variaciones de tamaño. Nódulo parcialmente calcificado de 5 mm en el segmento basal lateral del LID (imagen 208), sin variación de tamaño. No han aparecido otros nódulos. Algunos granulomas calcificados bilaterales menores de 3 mm, evidenciados en estudio previo, sin variaciones. Áreas de reticulado periférico y tenues opacidades en vidrio esmerilado bilaterales de predomino basal, con aisladas bronquiolectasias por tracción sin variación significativa. No se observa panalización. Atelectasias subsegmentarias basales posteriores. Mínimo enfisema pulmonar paraseptal. Superficies pleurales y pericardio sin alteraciones. Corazón de tamaño normal. Grandes vasos mediastínicos de trayecto normal. Persiste leve dilatación de la aorta ascendente hasta 40 mm. Ateromatosis cálcica subclavia izquierda y aórtica. No se observa linfonodos mediastínicos aumentados de tamaño. Esqueleto torácico sin lesiones traumáticas ni infiltrativas evidentes.
Impresión: Control nódulos pulmonares de características indeterminadas, sin variación de tamaño. Signos de enfermedad pulmonar difusa con escasos elementos de fibrosis, estable. Dilatación de aorta ascendente. Ateromatosis aortica.